Hallazgos:
Vía aérea principal permeable, levemente engrosada con algunas impactaciones mucosas distales. Atelectasias subsegmentarias en los lóbulos medio e inferior derechos. No se observa imágenes de condensación ni nódulos sospechosos. Granuloma calcificado en el lóbulo inferior izquierdo que corresponde a la imagen nodular visible en radiografía. Superficies pleurales y pericardio sin alteraciones. No se demuestra derrame pleural. Corazón de tamaño normal. Aorta de calibre normal-alto, con placas parietales calcificadas. Tronco de la arteria pulmonar de calibre levemente aumentado, mide 30 mm. Dilatación de la vena ácigos, hemi ácigos yvenas mamarias, secundaria a estenosis de la VCI. No se observa adenopatías mediastínicas ni hiliares. Lesión lítica de aspecto no agresivo en el aspecto posterior del cuerpo vertebral T11, sin cambios en los controles. Tiroides de tamaño aumentado y con nódulos. Hernia diafragmática posterior derecha, con ascenso de tejido adiposo y del riñón derecho. Incidentalmente se aprecian lesiones focales hepáticas, posiblemente quistes. Circulación colateral en la pared abdominal. Nefropatía crónica bilateral. Divertículos de colon.

Impresión:
Pequeño granuloma calcificado en el pulmón izquierdo. Atelectasias subsegmentarias derechas. Estenosis de VCI. Hernia diafragmática posterior derecha. Bocio multinodular.